Descripción de hallazgos: Adecuado contraste de arteria pulmonar y ramas principales. Actualmente no se observa defectos de llene compatibles con trombos en la circulación arterial pulmonar. El tronco de la arteria pulmonar es de calibre normal, mide 21 mm. Corazón de tamaño conservado, con una relación VD - VI menor a 1. no se observa derrame pericárdico. Aorta torácica de calibre normal. Linfonodos mediastínicos de tamaño normal. Vía aérea principal permeable. No se observan focos de condensación. Algunos fenómenos atelectásicos en lóbulos inferiores. Persiste el nódulo en vidrio esmerilado de 4 mm, en la periferia del lóbulo superior derecho, sin cambios. No se observa derrame pleural.
Impresión diagnóstica: Control de tromboembolismo pulmonar, sin evidencias de trombos en la actualidad. Pequeño nódulo en vidrio esmerilado pulmonar derecho, sin variaciones de tamaño.